Informe de TC de tórax

Hallazgos:
Arbol traqueo-bronquial principal permeable. Pulmones hipoinsuflados, no se observan imágenes de condensación. Pequeño nódulo calcificado de 3 mm en segmento ántero-medial del lóbulo inferior izquierdo. Quiste pulmonar aislado de 6,5 mm en el lóbulo inferior derecho. Superficies pleurales y pericardio sin alteraciones. Corazón de tamaño normal. Ateromatosis cálcica aorto-coronaria. Grandes vasos mediastínicos de calibre y trayecto conservado. No se observan linfonodos mediastínicos aumentados de tamaño. Hernia hiatal por deslizamiento. No se observan lesiones óseas destructivas en esqueleto torácico. Nódulo tiroideo hipodenso en polo inferior del lóbulo izquierdo.

Impresión:
Pequeño nódulo pulmonar calcificado, de aspecto benigno. Ateromatosis cálcica aorto-coronaria. Hernia hiatal.